TOMOGRAFÍA COMPUTADA DE TÓRAX
ANTECEDENTES CLÍNICOS: Control resección quiste hidatídico hepático, sospecha de colección en hipocondrio derecho.
HALLAZGOS: Vía aérea principal permeable. Atelectasia de gran parte del lóbulo inferior derecho y atelectasias subsegmentarias en lóbulo medio y base pulmonar izquierda. Moderado derrame pleural derecho, con densidad de líquido, sin signos de loculación. Grandes vasos mediastínicos permeables calibre conservado. Corazón de tamaño normal. Linfonodos paracardíacos derechos de hasta 10 mm. Linfonodos subaórticos calcificados. Esqueleto torácico sin lesiones destructivas. Pequeña hernia hiatal por deslizamiento.
IMPRESIÓN: Moderado derrame pleural derecho. Adenopatías paracardíacas derechas, posiblemente reactivas. Pequeña hernia hiatal.